Tomografía computada de tórax
Hallazgos: Se logra adecuado contraste a nivel de arteria pulmonar y ramas segmentarias. No se observa defectos de llene sugerentes de trombos. Arteria pulmonar a nivel de la bifurcación de calibre normal. Aorta de calibre normal. Cámaras cardiacas de tamaño aumentado, por dilatación de las cámaras izquierdas, sin desviación de septo y con relación VD/VI menor a 1. Árbol tráqueo-bronquial principal permeable. Pequeños focos de vidrio esmerilado en segmento apical del LSD, perihiliares y superior del lóbulo inferior derecho. Pequeños nódulos periféricos subpleurales en segmento anterior del lóbulo superior derecho y lingular de hasta 3 mm. No se observa nódulos sospechosos. Leve engrosamiento del intersticio axial. Derrame pleural bilateral moderado, sin signos de complicación. Atelectasia subsegmentaria basal izquierda. No se observa linfonodos mediastínicos aumentados de tamaño. Esqueleto óseo sin lesiones.
Impresión diagnóstica: Examen sin evidencias de tromboembolismo pulmonar. Derrame pleural bilateral moderado. Leves signos de congestión pulmonar. Cardiomegalia, con dilatación de cámaras izquierdas.